Descripción de hallazgos: Artefactos de movimiento. Examen técnicamente adecuado, con buena opacificación de la arteria pulmonar y sus ramas. No se observan defectos de llene en el árbol arterial pulmonar compatibles con trombos. Tronco de la arteria pulmonar de 27 mm de diámetro. Cardiomegalia. No se observa derrame pericárdico. Cámaras cardiacas de tamaño conservado, con relación VD/VI < 1. Grandes vasos mediastínicos sin alteraciones. No se observan linfonodos mediastínicos aumentados de tamaño. Moderado a severo derrame pleural bilateral, mayor a derecha. Árbol traqueo-bronquial principal permeable, con imagen sugerente de secreción traqueal. Engrosamiento septal bilateral, que impresiona de aspecto liso, de predominio hacia los lóbulos superiores. Focos de condensación y atelectasias pasivas basales subsegmentarias. No se observan nódulos mayores de 3 mm. Esqueleto torácico sin lesiones traumáticas ni infiltrativas evidentes. Lesión redonda e hipodensa de 15 mm en el segmento VII del hígado, no caracterizable en este estudio.
Impresión: Examen sin evidencias de tromboembolismo pulmonar. Moderado a severo derrame pleural bilateral, mayor a derecha asociada a focos de condensación y atelectasias pasivas basales subsegmentarias. Engrosamiento septal bilateral de predominio hacia los lóbulos superiores que puede corresponder a edema pulmonar. Cardiomegalia. Lesión focal hepática de 15 mm no caracterizable en este estudio.